TC DE TÓRAX

DESCRIPCIÓN DE HALLAZGOS:
Arbol traqueobronquial principal permeable. No observo nódulos ni masas pulmonares, tampoco signos de compromiso pulmonar intersticial. Mínimo derrame pleural izquierdo, con algunos fenómenos atelectásicos basales gravitatorio-dependientes. Corazón y grandes vasos mediastínicos de calibre normal, permeables. No se demostró adenopatías mediastínicas.

IMPRESIÓN:
Sin evidencias de extensión intratorácica en su enfermedad de base.